TOMOGRAFÍA COMPUTADA DE TÓRAX
HALLAZGOS: Tubo traqueal monobronquial derecho. Extensos focos de condensación con atelectasia de ambos lóbulos inferiores y segmentos posteriores de los lóbulos superiores, en relación a moderado-severo derrame pleural bilateral de reciente aparición, que se distribuye de manera no uniforme hacia las porciones de declive, sin engrosamiento ni realce pleural significativos. Bronquiectasias en el segmento anterior del lóbulo superior derecho y algunas opacidades en vidrio esmerilado peribronquiales en lóbulos superiores no evidentes en examen previo. Corazón de tamaño normal. Dilatación del tronco de la arteria pulmonar, mide 34 mm, sin variaciones. Aorta de trayecto y calibre normales. Placas de ateroma aortocoronarias. Circulación colateral en el mediastino de idéntica distribución. Algunas adenopatías mediastínicas aumentadas de tamaño, sin cambios. Esqueleto óseo sin lesiones destructivas ni infiltrativas evidentes. Dilatación del esófago torácico, con contenido líquido. Ha aparecido marcado edema de las partes blandas de la pared torácica.
IMPRESIÓN DIAGNÓSTICA: Condensación-atelectasias de segmentos posteriores de los lóbulos superiores y de los lóbulos inferiores de ambos pulmones, asociadas a algunas áreas en vidrio esmerilado peribronquiales que sugieren compromiso inflamatorio-infeccioso. Moderado a severo derrame pleural bilateral. Intubación monobronquial derecha. Edema de las partes blandas de la pared torácica. Resto del examen sin variaciones significativas.